TOMOGRAFÍA COMPUTADA DE TÓRAX

DESCRIPCIÓN DE HALLAZGOS:
Se logra adecuado contraste a nivel de la arteria pulmonar y sus ramas. El tronco de la arteria pulmonar mide 28 mm En la arteria pulmonar y sus ramas no se identifican defectos de llene sugerentes de trombos. Traqueostomía. Árbol tráqueo-bronquial principal permeable. Moderado a severo derrame pleural izquierdo, loculado asociado a engrosamiento nodular de la pleura, con un nódulos de hasta 16 mm . Leve derrame pleural derecho, no se demostro realce de las hojas pelurales. Atelectasia basal derecha y lingular-basal a izquierda. Nódulos pulmonares derechos de hasta 7 mm. Bronquiolectasias por tracción en lóbulos medio e inferior derecho. Grandes vasos mediastínicos de trayecto y calibre normal. Calcificaciones parietales de aorta y coronarias. Corazón de tamaño normal. Adenopatías mediastínicas pretraqueales, prevasculares , paracardiacas y subaorticas Via venosa central subclavia derecha con extremo distal en vena cava superior. Sonda enteral con extremo distal en abdomen.

IMPRESIÓN DIAGNÓSTICA:
Examen sin evidencia de tromboembolismo pulmonar actual. Engrosamiento pleural nodular izquierdo asociado a moderado derrame loculado ipsilateral, plantea compromiso neoplasico pleural. Leve derrame pleural derecho. Nódulos pulmonares derechos de aspecto indeterminado. Adenopatías mediastínicas. Ateromatosis aortica y arterias coronaria.